TC de tórax
Hallazgos: Tráquea y bronquios principales permeables. No se observa focos de consolidación. Bandas atelectásicas en los segmentos basales de ambos lóbulos inferiores. Pequeña atelectasia pasiva de los segmentos basales del lóbulo inferior izquierdo. Leve derrame pleural bilateral. Grandes vasos mediastínicos de trayecto y calibre conservados. Leve aumento de tamaño de la silueta cardíaca. No se identifica linfonodos mediastínicos aumentados de tamaño. Pequeña hernia hiatal por deslizamiento.
Impresión: Leve derrame pleural. Cardiomegalia leve. Atelectasias subsegmentarias de lóbulos inferiores.